Informe de TC de tórax

Descripción de hallazgos:
Árbol traqueo-bronquial principal permeable. Pequeña saliente de perfil alargada en la pared anterior de la tráquea, asociada a aumento de densidad de las partes blandas cervicales anteriores en línea media, posiblemente secuelas de traqueostomía. Compromiso pulmonar multifocal bilateral, caracterizado por vidrio esmerilado y opacidades reticulares de distribución predominantemente peribroncovascular, sin claro gradiente craneocaudal, con algunas bronquiolectasias periféricas a aisladas, sin evidencia de panalización. No se observa nódulos pulmonares sospechosos. Pequeño nódulo en el segmento posterior del LSD (imagen 61), mide 3 mm. No se observa derrame pleural ni neumotórax. Corazón de tamaño normal, pericardio fino. Tronco arterial pulmonar de 39 mm. Restantes vasos mediastínicos de calibre normal. No se observa linfonodos mediastínicos aumentados de tamaño. Esqueleto torácico sin lesiones traumáticas ni infiltrativas evidentes.

Impresión:
Enfermedad intersticial difusa con predominio de vidrio esmerilado, con patrón inconsistente con UIP. Dilatación del tronco arterial pulmonar sugerente de hipertensión pulmonar.